Informe de TC de tórax
Hallazgos: Árbol tráqueo-bronquial principal permeable, de calibre conservado. Grandes vasos mediastínicos de trayecto y calibre conservados. Aterosclerosis aórtica y de arterias coronarias. Pulmones bien insuflados, con enfisema centroacinar, paraseptal y panacinar bilateral y difuso, con formación de bulas, las de mayor tamaño en ambos ápices pulmonares y en los segmentos basales anterior y lateral del lóbulo inferior derecho. Se observan varios nódulos sólidos con calcificaciones, de aspecto benigno en ambos pulmones el mayor de ellos de 15 mm. Además se observan nódulos no calcificados, al menos 7, el mayor de ellos en la base izquierda adyacente a la superficie del diafragma de 9.5 mm.. No se observan imágenes de condensación No se observa derrame pleural. Se observa un linfonodo de 12 mm en ventana aortopulmonar. No se observan otros linfonodos aumentados de tamaño. Corazón de tamaño normal.
Impresión: Enfisema pulmonar severo con bulas bilaterales. Nódulos pulmonares de naturaleza indeterminada. Linfonodo mediastínico levemente aumentado de tamaño.